Hallazgos: Árbol tráqueo-bronquial principal permeable. Grandes vasos mediastínicos de trayecto y calibre normal. Placas cálcicas en aorta y arterias coronarias. Pulmones bien insuflados, sin imágenes de condensación. Algunos nódulos calcificados de aspecto benigno. No se observa derrame pleural. No se observa linfonodos mediastínicos aumentados de tamaño. Corazón de tamaño normal. Nódulo tiroideo derecho de 7 mm.
Impresión: Nódulo tiroideo derecho. Aterosclerosis aórtica y coronaria.